Hallazgos:
Árbol tráqueo-bronquial principal permeable. Grandes vasos mediastínicos de calibre normal. Arteria subclavia derecha aberrante como variante. Pulmones bien insuflados, sin imágenes de condensación. Adenopatías hiliares izquierdas hipervasculares, de contornos bien delimitados y con centro hipodenso, de hasta 24 mm. Nódulo sólido central de 21 mm en el LII, de similar estructura que las adenopatías hiliares Nódulos periféricos en el LII (3) de hasta de 8 mm. No se observa derrame pleural. No se observa linfonodos mediastínicos aumentados de tamaño. Corazón de tamaño normal. Nódulo profundo en la pared torácica izquierda de 13 mm adyacente a la escápula.

Impresión:
Lesiones hipervasculares en hilio izquierdo, compatibles con implantes secundarios. Nódulos sólidos en LII de naturaleza indeterminada, que posiblemente también correspondan a lesiones secundarias. Nódulo de aspecto metastásico de pared torácica izquierda